Informe de TC de tórax
Hallazgos: Árbol tráqueo - bronquial principal permeable, con pequeños divertículo traqueal y traqueocele posterior derecho . No se observa imágenes de condensación ni nódulos mayores de 4 mm. Superficies pleurales y pericardio sin alteraciones. Corazón de tamaño normal. Grandes vasos mediastínicos de calibre y trayecto conservado. No se observan linfonodos mediastínicos aumentados de tamaño. En el esqueleto torácico no se observa lesiones óseas traumáticas ni destructivas.
Impresión: Examen sin hallazgos de significado patológico.